TC de tórax

Descripción de hallazgos:
Traqueostomía con extremo distal a 7 cm de la carina. Abundante cantidad de secreciones en tráquea, carina y bronquios principales. Signos de segmentectomía parcial del lóbulo superior derecho. Persiste el foco de condensación con atelectasia del segmento apical del lóbulo superior derecho, sin cambios respecto a estudios previos. Ha aparecido una condensación con broncograma aéreo del segmento lateral del lóbulo medio. Ascenso del hemidiafragma derecho. Moderado enfisema centrolobulillar. Atelectasia parcial de los lóbulos inferiores. Neumotórax loculado apical derecho con una pequeña extensión hacia la pared torácica anterolateral. Derrame pleural bilateral moderado, sin cambios respecto a examen previo. Material de sutura apical en el pulmón derecho. Grandes vasos de tamaño y trayecto normal. Ateromatosis aórtica. Catéter venoso central subclavio izquierdo con extremo distal en aurícula derecha. Corazón de tamaño aumentado globalmente. Ateromatosis coronaria. Derrame pericárdico leve. Sonda nasoenteral con extremo distal en posición gástrica. Severa ascitis ya descrita en exámenes previos.

Impresión:
Control de condensacion apical derecha sin cambios y nuevo foco de condensación del lóbulo medio. Derrame pleural bilateral moderado, sin cambios. Neumotórax apical derecho loculado, sin variación respecto a examen previo. Cambios post quirúrgicos del lóbulo superior derecho. Ateromatosis aórtica y coronaria. Severa cantidad de ascitis.